HALLAZGOS:
Árbol tráqueo-bronquial principal permeable. No se identifica focos de condensación. Engrosamiento intersticial con septos e intersticio axial de predominio en las bases, mayor a derecha. Tenue patrón en mosaico pulmonar bilateral, con vidrio esmerilado bilateral de distribución en parche y predominio central y escasos lobulillos hipodensos en el lóbulo superior izquierdo que se acentúan durante la espiración. Nódulo pulmonar sólido en el segmento basal lateral derecho, de 5 mm (imagen 93). Derrame pleural bilateral de leve cuantía. Pericardio sin alteraciones. Corazón aumentado de tamaño. Ateromatosis cálcica de arteria descendente anterior. Aumento de calibre del tronco de la arteria pulmonar, mide hasta 32 mm. Resto de grandes vasos mediastínicos de calibre y trayecto normales. Calcificaciones parietales de aorta torácica descendente. Adenopatías hiliares bilaterales y mediastínicas a nivel prevascular y paratraqueales inferiores de hasta 10 mm. Adenopatías de hasta 14 mm a nivel cervical inferior izquierdo. Esqueleto torácico sin lesiones destructivas ni traumáticas evidentes.

IMPRESIÓN:
Signos de edema pulmonar. Derrame pleural bilateral. Aumento de calibre de la arteria pulmonar que puede estar en contexto de hipertensión pulmonar. Pequeñas adenopatias hiliares, mediastínicas y cervicales inferiores, inespecíficas. Cardiomegalia. Nódulo pulmonar de naturaleza indeterminada. Ateromatosis aorto-coronaria.